Tomografía computada de tórax
Hallazgos: Examen técnicamente adecuado, con buena opacificación de la arteria aorta. Flap de disección aórtica conocida, con inicio inmediatamente distal al ostium de la arteria subclavia izquierda, extendiéndose hacia distal, con parcial permeabilidad del lumen falso. Presenta mayor tamaño del lumen verdadero, determinando leve mayor magnitud del lumen falso, con aumento del diámetro de la aorta descendente. En la aorta descendente mide hasta 40 x 45 mm. (En TC del 12/08/17 media 33 x 35 mm) Porción sinusal y aorta ascendente, de calibre y trayecto conservados. Arterias coronarias con tenues calcificaciones parietales. Arco aórtico y troncos supraaórticos de calibre y trayecto conservados. Como variante anatómica existe un origen común del tronco braquiocefálico y de la arteria carótida izquierda. Arteria pulmonar de calibre normal, sin defectos de llenes evidentes. No se observan linfonodos mediastínicos aumentados de tamaño. Superficies pleurales y pericardio sin alteraciones. Árbol traqueo-bronquial principal permeable. Pulmones adecuadamente insuflados, sin imágenes de condensación ni nódulos.
Impresión: Control de disección aórtica conocida, con aumento de los diámetros máximos de la aorta descendente, que pudiese reflejar signos de resangrando. Controlar.